Tomografía computada de tórax

Hallazgos:
Árbol traqueo-bronquial principal permeable. No se observa focos de condensación ni nódulos pulmonares mayores de 4 mm. Persiste sin cambios el nódulo calcificado en el segmento anterior del LSI (imagen 123). Discreto engrosamiento pleuropulmonar apical bilateral, inespecífico. No se observa derrame pleural ni pericárdico. Corazón de tamaño normal. Grandes vasos mediastínicos de calibre y trayecto normales. No se observa linfonodos mediastínicos ni hiliares aumentados de tamaño. Cambios postquirúrgicos en pared torácica en la región toracoabdominal izquierda, con resección de arcos costales, sin variaciones significativas con respecto al estudio previo. El resto de esqueleto torácico sin lesiones traumáticas ni infiltrativas evidentes. Lesión esclerótica del aspecto anterior del cuerpo vertebral de T12, sin cambios, de aspecto degenerativo.

Impresión:
Control de condrosarcoma operado, sin evidencias de diseminación torácica.